Descripción de hallazgos: Árbol traqueo-bronquial principal permeable. No se observan imágenes de condensación ni nódulos mayores de 5 mm. El pequeño nódulo superior derecho no presentan variaciones al comparar con estudio anterior. Superficies pleurales y pericardio sin alteraciones. Corazón de tamaño normal. Grandes vasos mediastínicos de trayecto y calibre normal. No se observan linfonodos mediastínicos aumentados de tamaño. Pequeños hemangiomas en cuerpos vertebrales.
Impresión diagnóstica: Sin evidencias de diseminación intratoracica.